TC de tórax
Antecedentes clínicos: Obs tromboembolismo pulmonar.
Descripción de hallazgos: En el territorio vascular pulmonar no se observan defectos de llene que sugieran trombos. El tronco de la arteria pulmonar del lado, mide 24 mm. Corazón de tamaño normal sin signos de sobrecarga derecha. Aorta torácica de trayecto y calibre conservado. Linfonodos hiliares y mediastínicos normales. Tráquea y bronquios permeables. Parénquima sin focos de condensación. Atelectasias basales posteriores bilaterales. Granuloma calcificado izquierdo. No se observa derrame pleural. Nódulos tiroideos de hasta 16 mm. Fractura por aplastamiento de T11. Pequeño quiste renal izquierdo.
Impresión diagnóstica: Examen sin evidencias de tromboembolismo pulmonar. Atelectasias basales posteriores bilaterales.